Informe de TC de tórax
Descripción de hallazgos: Árbol traqueobronquial principal permeable. Pequeño nódulo calcificado yuxtadiafragmatico en el segmento basal anterior del lobulo inferior derecho. Pequeña densidad lineal en el seno costofrénico derecho, que no ha variado significativamente respecto a control previo. No hay signos de derrame pleural. Corazón y grandes vasos mediastínicos sin alteraciones. No hay evidencias de adenopatías mediastínicas. Reservorio de quimioterapia subcutáneo con catéter a nivel de vena cava superior.
Impresión: Examen sin evidencias de extensión intratorácica de su enfermedad de base. Pequeño granuloma calcificado del lobulo inferior derecho sin variaciones.